TOMOGRAFÍA COMPUTADA DE TÓRAX

DESCRIPCIÓN DE HALLAZGOS:
Árbol traqueo-bronquial principal permeable. Pulmones sin imágenes de condensación ni nódulos sospechosos. Nódulo poligonal de 6 mm, en el plano cisural del segmento anterior del LSD (imagen 73) posiblemente un linfonodo intrapulmonar. Bandas parenquimatosas densas en lóbulo medio y lóbulo inferior izquierdo, de aspecto atelectásico. Superficies pleurales y pericardio sin alteraciones. Corazón de tamaño normal. Grandes vasos mediastínicos de trayecto y calibre normales. No se observa linfonodos mediastínicos aumentados de tamaño. Esqueleto torácico sin lesiones traumáticas ni infiltrativas evidentes.

IMPRESIÓN DIAGNÓSTICA:
Examen sin hallazgos significativos.